DESCRIPCIÓN DE HALLAZGOS:
Árbol tráqueo bronquial principal permeable. Pulmones adecuadamente insuflados, sin imágenes de compromiso intersticial, condensación ni nódulos. Superficies pleurales y pericardio sin alteraciones. Corazón de tamaño normal. Grandes vasos mediastínicos de trayecto normales. Dilatación de la arteria pulmonar, mide 30 mm. Ateromatosis mixta de la aorta con placas de ateroma de bordes irregulares. No se observan linfonodos mediastínicos aumentados de tamaño. Esqueleto torácico sin lesiones traumáticas ni infiltrativas evidentes.

IMPRESIÓN:
Sin hallazgos de significado patológico en parénquima pulmonar. Signos de hipertensión pulmonar. Ateromatosis de la aorta y arterias coronarias.